Hallazgos: Traquea y bronquios permeables, de calibre normal. No se observan focos de condensación. Persiste un nódulo completamente calcificado en el lóbulo inferior izquierdo sin cambios. Superficies pleurales normales, sin derrame. Aorta torácica y arteria pulmonar de calibre conservado. Corazón de tamaño normal. No se observan adenopatías hiliares o mediastínicas. No se identifican lesiones óseas.
Impresión: Sin hallazgos sugerentes de diseminación en el tórax.